TC de tórax
Hallazgos: Árbol tráqueo-bronquial principal permeable. Pulmones bien insuflados, sin imágenes de condensación. Atelectasias subsegmentarias bibasales. Nódulos pulmonares bilaterales menores de 4 mm. No se observa derrame pleural. No se observa linfonodos mediastínicos aumentados de tamaño. Corazón de tamaño normal. Grandes vasos mediastínicos de trayecto y calibre normal. Se observa nódulo hipodenso de hasta 25 mm y 6 Uh en la glándula suprarrenal derecha. Linfonodos de hasta 7 mm en ligamento gastrohepático, paraaórticos y mesentéricos. Se observa rasgo de fractura transverso del noveno arco costal derecho, sin desplazamiento significativo de segmentos. Imagen nodular mamaria derecha bien delimitada de 10 mm en cuadrante superointerno, probablemente corresponda a linfonodo.
Impresión: Fractura del noveno arco costal derecho. Pequeños nódulos pulmonares bilaterales de naturaleza indeterminada. Nódulo suprarrenale derecho sugerente de adenoma.